TC de tórax

Hallazgos:
Árbol traqueo-bronquial principal permeable. Pulmones adecuadamente insuflados, sin imágenes de condensación Leve enfisema paraseptal y centrolubillar Superficies pleurales y pericardio sin alteraciones. Corazón de tamaño normal. Tenues placas de ateromas en arterias coronarias. Grandes vasos mediastínicos de trayecto y calibre normales. No se observan linfonodos mediastínicos aumentados de tamaño. Esqueleto torácico sin lesiones traumáticas ni infiltrativas evidentes. Espondilosis dorsal Ambos lóbulos tiroideos aumentados de diámetro antero-posterior, miden hasta 32 mm. El hígado presenta varias imágenes quísticas de hasta 30 mm, en el segmento VII. Clips quirúrgicos en el lecho vesicular. Leve dilatación de vía biliar extrahepatica, mide 8.1 mm en el colédoco, sin un factor obstructivo evidente por este método

Impresión diagnóstica:
Leve enfisema pulmonar. Ateromatosis de arterias coronarias Quistes hepáticos sin cambios Leve dilatación de vía biliar extra hepática, sin un factor identificable por este método.